TC DE TÓRAX
HALLAZGOS: Árbol tráqueo-bronquial principal permeable. Tubo endotraqueal bien situado. Grandes vasos mediastínicos de trayecto y calibre normal. Catéter venoso central yugular derecho, con extremo distal en vena cava superior. Leve neumotórax izquierdo, de menor cuantía que en examen. Tubo de drenaje pleural en el ápice pulmonar ipsilateral. El enfisema de la pared torácica y cervical también ha disminuido significativamente, actualmente con mínimos indicios a nivel torácico. Persisten las condensaciones en los lóbulos inferiores y lóbulo medio de similar extensión, con densidad heterogénea e imágenes aéreas en su espesor que corresponde a necrosis pulmonar. Han aparecido algunos quistes pequeños con aspecto de neumatoceles. Numerosos nódulos centrolobulilllares en vidrio esmerilado en parénquima que comprometen la región peribronquial y la vía aérea distal compatible con cambios inflamatorios. Ha disminuido el derrame pleural derecho, en concordancia con la instalación de un tubo de drenaje pleural. El derrame bilateral es actualmente escaso. No se observa linfonodos mediastínicos aumentados de tamaño. Corazón de tamaño normal. Esófago con sonda avanzada al abdomen.
IMPRESIÓN DIAGNÓSTICA: Control de neumonia multifocal necrotizante sin mayor progresión al comparar con estudio anterior. Signos inflamatorios de la vía aérea distal y peribronquial (bronquiolitis). Leve derrame pleural bilateral. Leve neumotórax izquierdo.